TC DE TÓRAX
HALLAZGOS: Árbol traqueo-bronquial principal permeable. Pequeños nódulos calcificados de menos de 3 mm bilaterales sin cambios, de naturaleza benigna. No se observa nódulos sospechosos. No se observa focos de condensación. Superficies pleurales y pericardio sin alteraciones. Corazón de tamaño normal. Grandes vasos mediastínicos de trayecto y calibre normales. El tronco de la arteria pulmonar mide 21mm y la aorta ascendente mide 30mm. Placas de ateroma parietales aórticas. Linfonodos paracardiacos derechos de 3 mm (previamente 5 mm). Restantes linfonodos mediastínicos sin variaciones. Esqueleto torácico sin lesiones destructivas. Reservorio subcutáneo pectoral izquierdo con catéter con extremo en vena innominada. Pequeñas hernias diafragmáticas posteriores bilaterales con contenido adiposo.
IMPRESIÓN DIAGNÓSTICA: Disminución de tamaño de linfonodos paracardiacos derechos. Resto sin variaciones.